Descripción de hallazgos:
Árbol traqueobronquial principal permeable. Divertículo traqueal posterolateral posterolateral derecho sin cambios respecto estudio previo. Bronquiolectasias cilíndricas de los lóbulos superiores. No se observan focos de condensación pulmonares ni nódulos sospechosos. Ya no se observa los nódulos centrolobulillares con patrón en "árbol en brote". Atelectasia subsegmentaria lingular inferior. Tenue patrón de atenuación en mosaico pulmonar bilateral, que se acentúa en la espiración, con leve menor calibre de los vasos en las áreas hipodensas. Superficies pleurales y pericardio sin alteraciones. Grandes vasos mediastínicos de trayecto y calibre normal. Ausencia de representación de las venas yugular interna y braquiocefálica derechas, como secuela de trombosis. Placas de ateroma calcificadas del arco aórtica y aorta descendente. Pequeñas placas calcificadas en los orígenes de las arterias carótida común izquierda y subclavia derecha. Corazón de tamaño normal. No se observa derrame pericárdico. No se observan linfonodos mediastínicos aumentados de tamaño. Reservorio de quimioterapia subcutáneo en región pectoral derecha, con extremo distal en vena cava superior. Esqueleto torácico sin lesiones traumáticas ni destructivas.

Impresión:
Estudio sin evidencia de diseminación torácica del primario conocido. Resolución de la bronquiolitis infecciosa del lóbulo superior derecho. Signos de bronquiolitis constrictiva. Secuelas de trombosis de las venas yugular interna y braquiocefálica a derecha. Ateromatosis aórtica.